HALLAZGOS:
Árbol traqueo bronquial principal permeable. Se observan múltiples nódulos pulmonares sólidos, en ambos campos pulmonares, con calcificaciones centrales y excéntricas, algunos de ellos de márgenes mal definidos espiculados. Persiste extensos focos de relleno alveolar en el lóbulo superior derecho y lóbulo inferior izquierdo, que presenta densidad heterogénea, baja, tras la inyección de medio de contraste el tronco del LSD ha permanecido estable, mientras que el del LII ha aumentado de tamaño respecto a control previo. Múltiples quistes pulmonares, el mayor de ellos se ubica en el segmento apical del lóbulo superior derecho, mide 51 mm, asociado a opacidades en vidrio esmerilado que comprometen ambos campos pulmonares, la mayoría de ellas adyacentes a los focos de relleno alveolar. Se observa progresión de otros pequeños focos de relleno alveolar, principalmente a nivel del segmento apical del lóbulo superior derecho y del segmento lingular superior con respecto a examen previo. Adenopatías mediastínicas, paratraqueales a derecha, de hasta 16 mm lo que representa disminución de tamaño con respecto a examen previo. Signos de trombosis crónica de la vena braquio cefálica izquierda y vena cava superior, con desarrollo de amplia circulación colateral en la pared torácica, hacia sistema acigos. Aorta de calibre y trayecto normal. La aorta ascendente mide 36 mm. Arteria pulmonar de calibre aumentado mide 36 mm. No se observan defectos de llene. Corazón de tamaño normal. No se observa derrame pleural ni neumotórax.

IMPRESIÓN DIAGNÓSTICA:
Condensaciones pulmonares bilaterales hipodensas estables. Disminución de tamaño de adenopatías mediastínicas. Algunos focos de relleno alveolar, en especial hacía el LSI, han progresado respecto a estudio previo. El componente en vidrio esmerilado, quistes pulmonares y nódulos calcificados, es compatible con amiloidosis asociado a neumonia interstical linfoidea, y permanece estable. Dilatación del tronco de la arteria pulmonar, compatible con hipertensión pulmonar. Trombosis crónica de la vena cava superior.